TC de tórax
Hallazgos: Arbol tráqueo bronquial principal permeable. El parénquima pulmonar se observo moderado enfisema y distribución preferente en centro lobulillar en lóbulos superiores. No observo masas pulmonares ni áreas de condensación. No observo adenopatías mediastínicas. La aorta y la arteria pulmonar presentan calibre normal. Corazón de tamaño normal. No observo alteraciones pericárdicas ni derrame pleural.
Impresión: Moderado enfisema pulmonar.